HALLAZGOS:
Disminución significativa de la carga embólica de las ramas del árbol arterial pulmonar, con signos de repermeabilización de algunas ramas segmentarias, particularmente en relación al LSI. Persisten las imágenes de trombosis parcial en las arterias interlobar y en ramas para lóbulo inferior derecho y lóbulo inferior izquierdo, en ramas segmentarias del lóbulo superior derecho y subsegmentarias de lóbulos inferiores. Leve derrame pericárdico. El tronco de la arteria pulmonar mide de 28 mm. En este control se aprecia aún leve incremento de la relación VD/VI . Ha aumentado el derrame pleural bilateral, siendo moderado a derecha y severo a izquierda. Árbol traqueobronquial principal permeable. Pulmones escasamente insuflados. Atelectasia de lóbulos inferiores y subsegmentarias de lóbulos superiores y regiones medias. Resto sin cambios.

IMPRESIÓN DIAGNÓSTICA:
Control de tromboembolismo pulmonar, con repermeabilización de algunas ramas segmentarias y significativa menor carga embólica respecto a estudio previo. Persisten algunos signos sugerentes de sobrecarga del VD. Aumento del derrame pleural bilateral, siendo moderado a severo. Atelectasia de ambos lóbulos inferiores.